Tomografía computada de tórax

Descripción de hallazgos:
Vía aérea principal permeable. Los múltiples nódulos pulmonares de predominio en lóbulos superiores han tenido un comportamiento variable y han aumentado en número. La mayoría muestra mayor tamaño y se ha definido mejor, siendo actualmente sólidos, como p.ej. los nódulos apicales derechos e izquierdos en este control miden hasta 9 mm (imagen 59). Actualmente el nódulo de mayor tamaño se ubica en el segmento apicoposterior del lóbulo superior izquierdo y mide 14 mm (imagen 71). Otros nódulos se han mantenido estables, p.ej. el nódulo en segmento lateral del lóbulo inferior derecho (imagen 183), que correspondía al de mayor tamaño descrito en el examen previo. También se han resuelto, aunque en menor cantidad, algunos de los nódulos previamente visibles, p.ej. un nódulo sólido en segmento ápico posterior de lóbulo superior izquierdo que antes medía 6 mm (imagen 75 en examen previo) y otro subpleural en el mismo segmento que actualmente es de menor tamaño y densidad (imagen 101 en estudio previo). Las condensaciones peribroncovasculares y periféricas del lóbulo inferior derecho y língula han disminuido significativamente persisten algunas bandas parenquimatosas. No han aparecido nuevos focus de condensación. No se identifica derrame pleural ni pericárdico. Corazón de tamaño normal. Grandes vasos mediastínicos de trayecto y calibre normales. No se identifican adenopatías mediastínicas. No se observan lesiones evidentes en esqueleto torácico de aspecto agresivo. Cambios postquirúrgicos en manubrio esternal, donde se ha resuelto el enfisema y la pequeña colección hidroaérea.

Impresión:
Nódulos pulmonares de comportamiento variable y predominio en lóbulos superiores, que en su mayoría han aumentado de tamaño y número, mientras otros se mantienen estables o se han resuelto. Diminución de las condensaciones pulmonares. Considerar dentro de las posibilidades neumonía organizada o menos probable neumonía eosinófila. Cambios postquirúrgicos en manubrio esternal, con resolución de la colección hidroaérea. Resto sin cambios.